Descripción de hallazgos:
Cáncer de colon etapa IV quimioterapia. Se compara con examen de enero de 2019. Hallazgos. Vía aérea principal permeable. Leve engrosamiento difuso de las paredes bronquiales. No se observa focos de condensación ni nódulos pulmonares. Banda atelectásica en el segmento anterior del lóbulo superior derecho. No se observa derrame pleural. Menor calibre de las venas yugular interna y subclavia derechas, asociadas a circulación colateral mediastínica y de la pared torácica, posiblemente por trombosis crónica. Placas de ateroma parcialmente calcificadas aórticas y en el origen de los troncos supraaórticos. Corazón de tamaño normal, no se observa derrame pericárdico. Linfonodos mediastínicos normales. Pequeño nódulo calcificado tiroideo derecho. Reservorio de quimioterapia cutáneo en región pectoral derecha, con extremo de catéter en vena cava superior. Sin lesiones óseas de carácter destructivo.

Impresión:
Sin evidencias de diseminación secundaria. Ateromatosis aórtica. Nódulo tiroideo derecho.